Descripción de hallazgos:
Árbol tráqueo-bronquial principal permeable. Engrosamiento difuso de las paredes bronquiales y fenómenos de impactación mucosa en la vía aérea distal. Bronquiectasias cilíndricas en lóbulo superior e inferior derecho. Opacidades nodulares centrolobulillares bilaterales, algunas con disposición en árbol en brote, principalmente en segmento posterior de lóbulo superior derecho y segmento superior de lóbulo inferior derecho. Opacidades parcheadas en vidrio esmerilado bilaterales, de predominio en lóbulo superior derecho. Pequeño foco de condensación periférico en el segmento basal lateral del lóbulo inferior derecho. Granuloma calcificado de 10 mm en segmento anterior del lóbulo superior derecho. No se identifica otros nódulos mayores de 4 mm. Superficie pleural sin alteraciones. Corazón de tamaño normal. Ateromatosis cálcica aorto-coronaria y de troncos supraaórticos. Tronco de la arteria pulmonar de calibre normal, mide 25 mm de diámetro. Adenopatías de hasta 13 mm paratraqueal inferior izquierda. No se identifica otros linfonodos aumentados de tamaño. Esqueleto torácico sin lesiones traumáticas ni infiltrativas evidentes. Cambios degenerativos en columna dorsal.

Impresión diagnóstica:
Bronquiectasias derechas. Pequeño foco de condensación del LID y signos de bronquiolitis infecciosa. Adenopatías mediastínicas izquierdas.